Hallazgos: Tráquea y bronquios principales permeables. Pulmones bien expandidos. atelectasias bibasales. leve derrame pleural bilateral. Corazón de tamaño normal. leve derrame pericárdico. Aorta toraxica de calibre normal, permeable sin disecciones. Arterias pulmonares permeables de calibre normal sin defectos de llene en segmentos adecuadamente contrastados.
Impresión: Atelectasias bibasales. Leve derrame pleural bilateral. Leve derrame pericárdico.